Hallazgos: Tráquea y bronquios principales permeables y de calibre normal. En el parénquima pulmonar no se observan focos de condensación, masas ni nódulos. Superficies pleurales normales. En el mediastino los grandes vasos presentan configuración y calibre normal. Corazón de tamaño conservado. No se observan linfonodos hiliares o mediastínicos aumentados de tamaño.
Impresión diagnóstica: Examen sin hallazgos significativos.